Tomografía computada de tórax

Hallazgos:
En el territorio vascular pulmonar no se observan defectos de llene que sugieran tromboembolismo. Aumento del diámetro del tronco de la arteria pulmonar (3,2 cm.). La relación ventrículo derecho- ventrículo izquierdo es menor de 1. Corazón aumentado de tamaño a expensas principalmente de las cavidades izquierdas. Atelectasia del segmento ápico posterior del lóbulo superior izquierdo asociado a bronquiectasias. Aumento de l tejido adiposo extrapleural adyacente en la región apical. Engrosamiento difuso de paredes bronquiales asociado a áreas de aumento de densidad en vidrio esmerilado y engrosamiento de las cisura compatible con insuficiencia cardíaca. Leve condensación subpleural basal bilateral. Ateromatosis aórtica y de arterias coronarias. No se observa linfonodos hiliares o mediastínicos aumentados de tamaño. Hígado de contorno nodular con aspecto de daño hepático crónico.

Impresión:
Examen sin hallazgos sugerentes de tromboembolismo pulmonar. Signos de insuficiencia cardíaca. Cardiomegalia. Signos de daño hepático crónico.